Informe de TC de tórax
Hallazgos: Examen técnicamente adecuado, con buena opacificación de la arteria pulmonar y sus ramas. Se observa defecto de llene central, compatible con trombo, en la arteria para el segmento anterior del LSI y língula, asocia aumento de calibre del vaso. Tronco de la arteria pulmonar de 30 mm de diámetro, de mayor calibre en examen previo. Cámaras cardiacas de tamaño conservado, con relación VD/VI < 1. Calcificaciones en el plano valvular aórtico y en arterias coronarias. Aorta de calibre normal, con placas ateromatosas calcificadas. Catéter de una terapia con extremo distal insinuado en aurícula derecha Conglomerado de adenopatías hiliar izquierdo y adenopatía paraaórtica, sin cambios significativos. Árbol traqueo-bronquial principal permeable. Opacidad pulmonar de base pleural en la língula asociado a leve engrosamiento pleural adyacente con compromiso extrapulmonar del plano muscular intercostal, sin cambios. No se identifican nuevos nódulos pulmonares ni lesiones líticas destructivas. Resto del examen sin otros hallazgos significativos a consignar.
Impresión diagnóstica: Tromboembolismo pulmonar multisegmentario, sin signos de sobrecarga cardíaca derecha. Dilatación del tronco de la arteria pulmonar. Resto del estudio sin cambios significativos.